Tomografía computada de tórax

Hallazgos:
Vía aérea principal permeable. Sin lesiones traqueales. Algunas bronquiectasias por tracción centrales. Calcificaciones parietales bronquiales. Opacidades reticulares regulares bilaterales, de predominio subpleural, mayores hacia las bases, sin cambios significativos respecto a estudio previo. También se observan algunas bronquiolectasias. No se observa panalización categórica. Los nódulos en vidrio esmerilado observados en el examen previo no son evidentes en este estudio. No se observa derrame pleural. Corazón de tamaño normal. Grandes vasos del mediastino de calibre normal. Ateromatosis aórtica. No se observan adenopatías del mediastino. No se observan lesiones óseas destructivas. Incurvación escoliótica de convexidad derecha de la columna toraco-lumbar.

Impresión:
Enfermedad pulmonar intersticial difusa fibrosante, de similares características con respecto a estudio previo. Ateromatosis aórtica.